Tomografía computada de tórax
Descripción de hallazgos: Tráquea y grandes bronquios permeables de calibre normal. Pulmones disminuidos de volumen, presenta múltiples focos de relleno alveolar en ambos campos pulmonares de predominio en lóbulos superiores, sin lesiones pulmonares cavitarias. Atelectasia parcial de ambos lóbulos inferiores. Derrame pleural leve a derecha y láminar izquierdo. Silueta cardíaca aumentada de tamaño. Grandes vasos del mediastino de calibre y trayecto normal. Linfonodos mediastínicos de menos de 10 mm no confluentes. No hay derrame pericárdico.
Impresión: Hallazgos a nivel pulmonares son sugerentes de neumonía multifocal, un diagnóstico diferencial lo constituye la hemorragia alveolar. Derrame pleural bilateral de leve cuantía. Cardiomegalia.